INFORME DE TC DE TÓRAX
HALLAZGOS: Traquea y bronquios principales permeables. Bronquiectasias en segmento medial del lóbulo medio, sin cambios. Condensaciones bibasales de leve mayor extensión a examen anterior. Han aparecido focos de condensaciones lobulillares en los segmentos posterior y apico posterior de los lóbulos superiores. Los focos de bronquiolitis, caracterizados por opacidades centrolobulillares e imágenes en árbol en brote, se han extendido también hacia los lóbulos superiores. Engrosamiento de paredes bronquiales. El tronco pulmonar mide 32 mm. Aorta de calibre normal. Placas de ateroma calcificado en aorta torácica, ramas supra aórticas y arterias coronarias. Corazón levemente aumentado de tamaño. No se observa derrame pleural ni pericárdico. No se observa linfonodos mediastínicos aumentados de tamaño. Tubo orotraqueal in situ. Catéter venoso central en vena cava superior. Sin otros hallazgos a consignar.
IMPRESIÓN: Compromiso pulmonar multifocal se aspecto inflamatorio infeccioso, con mayor extensión respecto a examen anterior.